Informe de TC de tórax
Descripción de hallazgos: Vía aérea principal permeable. No se observa condensaciones ni nódulos pulmonares mayores a 5 mm. No se identifica derrame pleural. Superficie pleural lisa. Pequeñas hernias diafragmáticas posteriores bilaterales con contenido adiposo. Grandes vasos mediastínicos permeables y de calibre normal. Corazón de tamaño conservado. Calcificaciones en las arterias coronarias. No se observa derrame pericárdico. No se identifica adenopatías mediastínicas. Esqueleto torácico sin lesiones infiltrativas.
Impresión: Sin evidencia de diseminación secundaria. Ateromatosis coronaria.